Hallazgos: Vía aérea principal permeable. Atelectasias en banda basal posterior derecha y lingular inferior. No se observa focos de condensación ni nódulos sospechosos. Superficies pleurales sin alteraciones. Cardiomegalia de predominio de cavidades izquierdas. Calcificaciones coronarias y en plano valvular aórtico. Pericardio fino. Dilatación de la aorta ascendente hasta 40 mm. Tronco de la arteria pulmonar mide 29 mm. Placas de ateroma calcificadas parietales aórticas No se observa linfonodos mediastínicos aumentados de tamaño. Nódulo suprarrenal izquierdo de 27 mm y -7 UH. Fracturas costales anteriores del quinto y sexto arcos derechos, sin desplazamiento significativo, de aspecto reciente. Secuela de fractura del cuarto arco costal anterior izquierdo. Cambios degenerativos multisegmentarios de la columna cervico-dorso-lumbar, con esclerosis reactiva de plataformas vertebrales L1-L2.
Impresión diagnóstica: Fracturas del quinto y sexto arcos costales derechos, no desplazadas y de aspecto reciente. Secuela de fractura del cuarto arco costal izquierdo. Cardiomegalia de predominio izquierdo. Dilatación de la aorta ascendente. Ateromatosis aortocoronaria. Adenoma suprarrenal izquierdo.